TC de tórax

Hallazgos:
Árbol traqueo-bronquial principal permeable. Leve engrosamiento bronquial difuso. Focos de opacidad en vidrio esmerilado bilateral y algunas imágenes iniciales de relleno alveolar, de distribución predominante peribroncovascular, con mayor compromiso en ambos lóbulos inferiores algo mayor a izquierda, lóbulo medio y lóbulo superior derecho. No se observa nódulos pulmonares de carácter sospechoso. Superficies pleurales y pericárdica sin alteraciones. Corazón de tamaño normal. Grandes vasos mediastínicos de calibre y trayecto normales. Placas de ateroma calcificadas en el arco aórtico y en el origen de algunos vasos supraaórticos. No se observan linfonodos mediastínicos mayores de 10 mm. Esqueleto torácico sin lesiones traumáticas ni infiltrativas evidentes. Calcificaciones con el aspecto de granulomas en hígado y bazo.

Impresión:
Opacidades en vidrio esmerilado bilaterales y focos de relleno alveolar, que pueden ser de origen inflamatorio - Infeccioso. Ateromatosis aórtica y de vasos supraaórticos.